Informe de TC de tórax
Descripción de hallazgos: Examen técnicamente adecuado, con buena opacificación de la arteria pulmonar y sus ramas. No se observan defectos de llene en el árbol arterial pulmonar compatibles con trombos. Tronco de la arteria pulmonar de 31 mm de diámetro. Cámaras cardiacas de tamaño conservado, con leve crecimiento de las cavidades derechas. Grandes vasos mediastínicos de calibre conservado. Ateromatosis calcificada aórtica, coronaria y de vasos supraaórticos. No se observan linfonodos mediastínicos mayores a 10 mm. No se observan focos de condensación, derrame pleural ni neumotórax. Tráquea y bronquios principales permeables. Atelectasias subsegmentarias basales derechas y atelectasias parciales de los lóbulos medio e inferior izquierdo. Tenues opacidades nodulares en vidrio esmerilado basales izquierdas, que pueden estar en contexto inflamatorio - infeccioso. Cambios degenerativos de la columna dorsal. Esplenomegalia.
Impresión: Examen sin evidencias de tromboembolismo pulmonar. Atelectasias parciales de los lóbulos medio e inferior izquierdo y atelectasia subsegmentaria del lóbulo inferior derecho. Tenues opacidades nodulares en vidrio esmerilado basales izquierdas que pueden estar en contexto inflamatorio - Infeccioso.